TC DE TÓRAX
HALLAZGOS: Volúmenes pulmonares conservados, identificándose algunas imágenes de aspecto cicatricial en ambos vértices pulmonares. Pequeños nódulos calcificados, los mayores de 3 mm en segmento apical del lóbulo inferior derecho y segmento posterior del lóbulo inferior izquierdo, sin cambios respecto de estudio previo. En ambos segmentos apical y ápico-posterior del lóbulo superior derecho y lóbulo superior izquierdo, respectivamente se observa pequeñas imágenes nodulares, correspondientes a contenido bronquial, mas probablemente impactación mucosa. Nodulo de 5 mm en vidrio esmerilado en segmento apicoposterior del LSI, sin cambios respecto a TAC anterior.. Tráquea y bronquios fuentes de trayecto y calibre conservado, permeables. Corazón y grandes vasos de aspecto tomográfico conservado. No se observan adenopatías mediastínicas, hiliares ni axilares. No hay derrame pleural ni pericárdico. Pequeña hernia de Bochdalek a izquierda con contenido de tejido adiposo.
IMPRESIÓN DIAGNÓSTICA: Pequeños granulomas calcificados estables. Nódulo subsolido del LSI, estable.